DESCRIPCIÓN DE HALLAZGOS:
Tráquea y bronquios principales permeables. En el parénquima pulmonar no se observa focos de condensación, masas ni signos de compromiso pulmonar intersticial. En el mediastino no se observa adenopatías. Como variante anatómica hay arteria subclavia derecha aberrante retroesofágica. Aorta torácica de calibre normal. Arteria pulmonar de calibre y trayecto normal y permeable. Corazón de tamaño conservado, pericardio fino. No hay derrame pleural. El esófago torácico es de características tomográficas normales.

IMPRESIÓN DIAGNÓSTICA:
Variante anatómica del arco aórtico según lo descrito, resto sin hallazgos de significado patológico.